TC de tórax

Hallazgos:
Árbol tráqueo-bronquial principal permeable. Opacidades parcheadas en vidrio esmerilado de predominio peribroncovasculares, asociadas a condensaciones en el lóbulo superior derecho, la língula y ambos lóbulos inferiores. Leve engrosamiento septal apical. Ha aumentado el derrame pleural bilateral, actualmente de leve a moderada cuantía a derecha y leve a izquierda. No se observa neumotórax. Corazón aumentado de tamaño. Calcificaciones coronarias. Derrame pericárdico laminar. Grandes vasos mediastínicos de trayecto normal. El tronco de la arteria pulmonar mide 28 mm. Ateromatosis cálcica del arco aórtico. Dilatación de las venas pulmonares. Catéter venoso derecho de inserción periférica con extremo distal en vena cava superior. No se observan linfonodos mediastínicos mayores de 10 mm. No se observan lesiones óseas de aspecto agresivo. Sonda de alimentación con extremo distal en estómago. Cirrosis hepática con signos de hipertensión portal caracterizada por esplenomegalia y ascitis. Lesiones focales hepáticas hipodensas, sin cambios..

Impresión diagnóstica:
Opacidades en vidrio esmerilado y de condensación bilaterales de posible etiología inflamatoria-infecciosa. Dentro de las posibilidades diagnósticos cabe mencionar una neumonia covid. Cardiomegalia. Leve derrame pleural bilateral mayor a derecha. Derrame pericárdico laminar. Ateromatosis aortocoronaria.